Informe de TC de tórax
Hallazgos: Venas subclavias, yugulares, braquiocefálicas y cava superior permeables y de calibre conservado. Catéter yugular derecho con extremo distal en aurícula derecha. Tronco arterial pulmonar permeable, mide 32 mm, sin trombos en sus ramas principales, las ramas lobares y segmentarias presentan trayecto tortuoso y amputación brusca. Aorta torácica permeable y de calibre conservado, sin flap de disección ni hematoma intramural. Dilatación de arterias bronquiales, que emergen desde la arteria subclavia izquierda proximal y del arco aórtico, con dos aneurismas, de 12 y 8 mm, en la región paratraqueal inferior izquierda. Troncos supraaórticos permeables. Corazón aumentado de tamaño en forma difusa. Calcificación del anillo mitral. No se observa derrame pericárdico. Linfonodos mediastínicos prevasculares y paratraqueales superiores e inferiores no mayores de 10 mm. Derrame pleural leve bilateral, discretamente mayor a derecha. Vía aérea principal permeable. Engrosamiento liso del intersticio axial y periférico asociado a vidrio esmerilado perihiliar bilateral de predominio en lóbulos inferiores. No se observa focos de condensación ni nódulos pulmonares sospechosos. Esqueleto torácico sin lesiones destructivas.
Impresión diagnóstica: Signos de congestión pulmonar. Leve derrame pleural bilateral. Dilatación y aneurismas de arterias bronquiales y signos de hipertensión pulmonar. Cardiomegalia.